Hallazgos:
Examen limitado parcialmente por artefacto de movimiento, en estas condiciones: Árbol traqueo-bronquial principal permeable. Pulmones sin imágenes de condensación ni nódulos sospechosos. Superficies pleurales y pericardio sin alteraciones. Corazón de tamaño normal. Grandes vasos mediastínicos de trayecto y calibre normales. No se observan linfonodos mediastínicos aumentados de tamaño. Esófago levemente dilatado con contenido líquido, sin engrosamientos parietales evidentes. Pequeño linfonodo paraesofágico inferior de 4 mm. Glándula tiroides aumentada de tamaño en forma difusa. Calcificación de 5 mm en la mama derecha, de aspecto no agresivo. Esqueleto torácico sin lesiones traumáticas ni destructivas evidentes. Cambios degenerativos en columna dorsal.

Impresión:
Examen sin evidencias de diseminación al tórax. Leve dilatación esofágica. Bocio.